Hallazgos: Árbol traqueo-bronquial principal permeable. No se observa nódulos pulmonares. Superficies pleurales y pericardio sin alteraciones. Corazón de tamaño normal. Grandes vasos mediastínicos de calibre y trayecto conservado. No se observa adenopatías mediastínicas. Esqueleto torácico sin lesiones traumáticas ni infiltrativas evidentes. Pequeña imagen sugerente de quiste tiroideo en lóbulo izquierdo.
Impresión diagnóstica: Examen sin evidencias de diseminación torácica.